TC de tórax

Hallazgos:
Árbol traqueo-bronquial principal permeable. Leve engrosamiento de las paredes bronquiales. Algunos focos en vidrio esmerilado centrolobulillares peribronquiolares en LM y língula asociado a bronquiolectasias e impactaciones mucosas. También hay pequeños focos de relleno alveolar en las regiones apicales de ambos pulmones asociadas a densidades centrolobulillares y otro de menor tamaño en la língula. Enfisema centrolobulillar moderado y paraseptal sustancial. Nódulo sólido de 7 mm en el segmento medial del lóbulo medio (imagen 166). Nódulos con aspecto del linfonodos en la cisura mayor derecha (imagen 131 y 135). Patrón de atenuación en mosaico bilateral, con menor número estructuras vasculares en las áreas hipodensas. Superficie pleural y pericardio sin alteraciones. Corazón de tamaño normal. Calcificaciones de arterias coronarias, de troncos supraaórticos y aórticas. Pequeña dilatación sacular del arco aórtico hacia la izquierda. Algunos linfonodos mediastínicos e hiliares, no superiores a 10 mm. No se observa lesiones óseas traumáticas ni destructivas. Pequeña hernia hiatal por deslizamiento.

Impresión diagnóstica:
Pequeños focos de relleno alveolar de lóbulos superiores y signos de bronquiolitis infecciosa bilateral. Nódulo pulmonar del lóbulo medio, de naturaleza indeterminada. Enfisema pulmonar. Ateromatosis aortocoronaria y pequeña dilatación sacular del arco aórtico. Pequeña hernia hiatal por deslizamiento.